TC de tórax

Hallazgos:
Árbol tráqueo-bronquial principal permeable. Grandes vasos mediastínicos de trayecto y calibre normal. Placas de ateroma en arco aórtico. Pulmones sin imágenes de condensación. En el pulmón derecho de observan 4 nódulos sólidos en el segmento anterior del lóbulo superior (imagen 56), lóbulo medio (imagen 77) y en los segmentos antero y latero basal del LID, el mayor de ellos mide hasta 5 mm (imágenes 83 y 93). El segmento posterobasal del LI presenta dos nódulos sólidos, el mayor mide 3 mm (103 y 109). Finas bandas atelectásicas bibasales. Pequeño quiste de 7 mm en el segmento posterobasal del LID, inespecífico. No se observa derrame pleural. No se observa linfonodos mediastínicos aumentados de tamaño. Corazón de tamaño normal. Calcificaciones parietales aórticas. Colapso del cuerpo vertebral T11. Barras y tornillos de fijación en cuerpos vertebrales entre T10 y T12.

Impresión:
Nódulos pulmonares bilaterales de naturaleza indeterminada.